Descripción de hallazgos: Árbol tráqueo-bronquial principal permeable. Fnas bandas atelectásicas en segmento basal posterior del lóbulo inferior izquierdo y nódulo de 7 mm en segmento basal posterior del lóbulo inferior derecho. Grandes vasos mediastínicos de trayecto y calibre normal. No se observa derrame pleural. No se observa linfonodos mediastínicos aumentados de tamaño. Corazón de tamaño normal. Glandulas suprarrenales normales.
Impresión: Pequeña opacidad nodular de naturaleza indeterminada en el lóbulo inferior derecho.